Tomografía computada de tórax
Hallazgos: Árbol traqueobronquial principal permeable. Se ha resuelto la bronquiectasia del segmento posterior del LSD, en su lugar se observa una opacidad alargada de 11 mm que impresiona corresponder a impactación mucosa (imagen 107). No se identifican focos de condensación ni nódulos sospechosos. Quiste aéreo de 8 mm en el lóbulo medio, sin cambios. Se mantiene el derrame pleural bilateral, de moderada cuantía a izquierda y leve a derecha. Atelectasias segmentarias basales izquierdas. No se observa neumotórax. Corazón de tamaño normal. No se observa derrame pericárdico. Dilatación del tronco de la arteria pulmonar, mide 32 mm y leve dilatación de la raíz aórtica. Ateromatosis cálcica del arco aórtico, vasos supraaórticos y aorta descendente. Adenopatía paratraqueal inferior izquierda de 12 mm (previo 7 mm), otro linfonodos mediastínicos menores de 10 mm, algunos de leve mayor tamaño. No se observan lesiones óseas de aspecto agresivo. Reservorio de quimioterapia en región pectoral derecha, con extremo distal del catéter en vena cava superior.
Impresión: Derrame pleural bilateral, mayor a izquierda, de similar cuantía. Adenopatía paratraqueal inferior izquierda. Ateromatosis aórtica. Dilatación de raíz aórtica y de arteria pulmonar.